Tomografía computada de tórax
Descripción de hallazgos: Vía aérea traqueo bronquial principal permeable. Compromiso intersticial difuso de distribución predominantemente subpleural y algo mayor hacia las bases, caracterizado por retículo asociado a bronquiectasias por tracción, y áreas en vidrio esmerilado (no como hallazgo predominante). El compromiso intersticial es de leve mayor extensión que en estudio previo. Algunos linfonodos aumentados de tamaño, paratraqueales superiores e inferiores prevasculares y subcarinal, la mayor de ellas subcarinal de 12.4 mm., de leve mayor tamaño respecto a estudio previo. No se observa derrame pleural. Grandes vasos de trayecto conservado, tronco de la arteria pulmonar mide 33 mm. Calcificaciones parietales de arco aórtico y coronarias. Leve cardiomegalia. Pericardio sin alteraciones.
Impresión: Enfermedad intersticial difusa fibrosa, con patrón de posible UIP, de mayor extensión que en examen previo.